Tomografía computada de tórax

Hallazgos:
Tráquea y bronquios principales permeables, de calibre normal. Pulmones adecuadamente insuflados. Sin condensación, nódulos, derrame pleural ni neumotórax. No se observa linfonodos mediastínicos mayores de 10 mm. Corazón de tamaño normal. Sin derrame pericárdico. Grandes vasos mediastínicos de trayecto y calibre normal. Esqueleto torácico sin lesiones infiltrativas ni traumáticas evidentes.

Impresión:
Estudio sin hallazgos patológicos.